Tomografía computada de tórax
Hallazgos: Examen técnicamente adecuado, con buena opacificación de la arteria pulmonar y sus ramas, no identificándose defectos de llene compatibles con trombos. El tronco de la arteria pulmonar mide 28 mm de diámetro. Cámaras cardiacas de tamaño conservado, con relación VD/VI < 1. Grandes vasos mediastínicos de trayecto y calibre habitual. Adenopatías de subaórtica, paratraqueales inferiores izquierdas, hiliar derecha y subcarinales de hasta 14 mm. Superficies pleurales y pericardio sin alteraciones. Arbol traqueo-bronquial principal permeable. Bronquiectasias cilíndricas en los segmentos basales posteriores de ambos lóbulos inferiores. Leve aumento de la densidad y extensión de las opacidades en vidrio esmerilado con aspecto “en empedrado”, especialmente en el lóbulo superior izquierdo. Se han agregado pequeños focos de condensación en la periferia del segmento posterior del LSI y en los segmentos superiores de ambos lóbulos inferiores, manteniéndose los focos de condensación en los segmentos basales de ambos lóbulos inferiores, los que presentan leve mayor extensión y densidad. Enfisema paraseptal sustancial y centro acinar leve asociado a pequeños focos de panalización en el segmento basal posterior a derecha, de similares características. Esqueleto torácico sin lesiones de aspecto agresivo. En la adquisición tardía de las extremidades inferiores se logra moderada cantidad de contraste en el sistema venoso, en éstas condiciones no se identifican defectos de llene categóricos compatibles con trombos en las venas ilíacas comunes, femorales y poplíteas. De forma incidental, en esta adquisición se identifica un trombo hipodenso en la aorta abdominal distal, que determina una estenosis algo menor de 50% de su lumen, su extensión es parcialmente visualizada en este estudio.
Impresión: Examen sin evidencia de tromboembolismo pulmonar ni TVP suprapoplítea. Aumento de la extensión y densidad de vidrio esmerilado y los focos de condensación, con aparición de pequeños focos de condensación en LSI y ambos lóbulos inferiores. Adenopatías mediastínicas e hiliar derecha posiblemente reactivas. Trombo hipodenso en la aorta abdominal distal, parcialmente obstructivo. Resto del estudio sin cambios significativos.